Informe de TC de tórax
Hallazgos: Vía aérea central permeable. Pulmones adecuadamente insuflados, nódulos y opacidades lineales calcificadas en el campo pulmonar derecho. No se identifican nódulos pulmonares sospechosos. En el esqueleto torácico no se identifican lesiones destructivas. Aorta torácica y arteria pulmonar de calibre normal, corazón de tamaño conservado. Tiroides aumentada de tamaño .
Impresión: Sin evidencia de diseminación torácica. Bocio.